Informe de TC de tórax

Descripción de hallazgos:
Árbol tráqueo-bronquial principal permeable. Grandes vasos mediastínicos de trayecto y calibre normal. Pulmones bien insuflados, sin imágenes de condensación. Nódulo calcificado de 2 mm en el segmento posterior del lóbulo superior derecho y lóbulo medio. Nódulo sólido menor de 4 mm en segmento basal posterior de lóbulo inferior derecho. No se observa derrame pleural ni neumotórax. No se observa linfonodos mediastínicos aumentados de tamaño. Corazón de tamaño normal. Pericardio sin alteraciones.

Impresión diagnóstica:
Nódulos calcificados de aspecto benigno de diámetro menor a 4 mm en regiones descritas. Nódulo sólido menor de 4 mm en lóbulo inferior derecho. De no existir factores clínicos de riesgo de neoplasia, las guías actuales de manejo recomiendan no controlar nódulos de ese tamaño.